TC de tórax
Hallazgos: Árbol tráqueo-bronquial principal permeable. Escasa secreciones en el tercio superior de la traquea. Grandes vasos mediastínicos de calibre normal. Elongación de la aorta descendente. Calcificaciones parietales aorticas. Pulmones bien insuflados, no se observan focos de condensación. En ambos campos pulmonares se observan múltiples nodulillos subpleurales calcificados y opacidades reticulares periféricas de predominio basal asociadas a bronquiolectasias por tracción. Nódulo de 8 mm subcisural del lóbulo superior izquierdo. No se observa derrame pleural. No se observa linfonodos mediastínicos aumentados de tamaño. Corazón de tamaño normal.
Impresión: Osificación pulmonar subpleural difusa asociada a fibrosis pulmonar. Nódulo pulmonar subcisural del lóbulo superior izquierdo.